TC de tórax
Hallazgos: Árbol traqueo-bronquial principal permeable. Engrosamiento de las paredes bronquiales. No se identifican focos de condensación ni nódulos sospechosos. Tenues densidades centrolobulillares de esmerilado, particularmente lóbulos superiores. Derrame pleural moderado bilateral. Pericardio fino. Cavidades cardíacas de tamaño normal. Calcificaciones en arterias coronarias. Grandes vasos mediastínicos de calibre y trayecto normal. El tronco arteria pulmonar mide 24 mm. Ateromatosis aórtica y de troncos supraaórticos calcificada. No se observan adenopatías hiliares o mediastínicas mayores 10 mm Esqueleto visible sin lesiones de aspecto agresivo.
Impresión: Derrame pleural moderado, bilateral. Tenues densidades centrolobulillares en lóbulos superiores, posiblemente por bronquiolitis respiratoria asociada a hábito tabáquico. Ateromatosis aórtica y coronaria.